TC de tórax

Hallazgos:
Acentuado artefacto por movimiento respiratorio y cardíaco. Contraste adecuado de la arteria pulmonar y sus ramas principales. No se observa defectos de llene sugerentes de trombos. Tronco arteria pulmonar de calibre normal. Cámaras cardíacas de tamaño normal, con relación VD/VI menor de 1. Aorta torácica de calibre conservado, permeable. No se observa adenopatías mediastínicas. Algunos linfonodos hiliares derechos calcificados. No se observa derrame pleural. Atelectasias bibasales. Vía aérea principal permeable.

Impresión diagnóstica:
Sin evidencias de tromboembolismo pulmonar.